Hallazgos: Tráquea y bronquios principales de configuración normal. En base pulmonar izquierda se identifica un área nodular de mayor densidad que puede corresponder a atelectasia pasiva hipoventilatoria. Pequeño nódulo de 2 mm en el segmento basal anterior del lóbulo inferior derecho. No se identifican masas pulmonares. Otro nódulo de similar tamaño se observa en el segmento basal anteromedial izquierdo. Pequeñas bronquiectasias en relación a los segmentos lingulares asociado a disminución de volumen e impactación mucosa de la vía aérea. No hay signos de derrame pleural ni neumotórax. Aorta torácica de hasta 41 mm a nivel de la raíz aórtica, con algunas calcificaciones en relación al botón aórtico. Arteria pulmonar y troncos supraaórticos permeables y de configuración normal. Corazón aumentado de tamaño. No se observan adenopatías hiliares o mediastínicas. Existe un engrosamiento parietal irregular concéntrico del esófago torácico en su tercio medio, a la altura de la aurícula izquierda de 4.1 x 2.8 x 2 cm en los diámetros cefalocaudal, transversal y anteroposterior respectivamente, que contacta la emergencia de la vena pulmonar inferior izquierda. Existe un plano de clivaje adiposo con estas estructuras. Linfonodo adyacente aumentado de tamaño de 8 mm. Dilatación proximal del esófago con contenido aéreo. En cortes abdominales bajos se identifican linfoadenopatías de hasta 16 mm en el ligamento gastrohepático y perigastricas.
Impresión: Engrosamiento parietal concéntrico del tercio medio del esófago torácico, que contacta la aurícula izquierda y la vena pulmonar inferior izquierda. Adenopatía adyacente y en el abdomen. Nódulo pulmonar derecho de naturaleza indeterminada. Atelectasia cicatricial y bronquiectasias en los segmentos lingulares. Cardiomegalia.